Informe de TC de tórax
Hallazgos: Artefacto movimiento e hipoinsuflación que limita el estudio. Tráquea y bronquios principales permeables. Pulmones poco insuflados, sin focos categóricos de condensación. Opacidades parenquimatosas en el aspecto posterior de ambos lóbulos inferiores, de aspecto atelectásico. No se observa derrame pleural ni pericárdico. Tronco la arteria pulmonar de calibre normal. Aumento de tamaño del corazón. Prótesis biológica en posición aórtica y calcificaciones coronarias. Leve dilatación de la aorta torácica ascendente, que mide hasta 42 mm de diámetro. Restantes segmentos de la aorta torácica de calibre normal. Presenta placas ateromatosas mixtas, con calcificaciones algo más abundantes en el arco. Tronco vasculares supraaórticos de configuración habitual, con placas ateromatosas mixtas y marcadamente elongados. Adenopatía hiliar derecha de 11 mm, inespecífica. Resto de los linfonodos mediastínicos menores de 10 mm. Marcapasos en región torácica superior izquierda, con electrodos con extremos distales en aurícula y ventrículo derechos. Signos de trombosis crónica de la yugular interna y vena braquiocefálica izquierdas, con desarrollo de colaterales, que no ha variado significativamente. Disminución de altura del aspecto anterior de los cuerpos vertebrales de T11 y de L1 y hundimiento de las plataformas superiores de T8 y L3. Alambres de esternotomía continuos. Resto del estudio sin nuevos hallazgos.
Impresión diagnóstica: Ateromatosis mixta aórtica y de troncos supraaórticos. Ateromatosis de vasos coronarios. Cardiomegalia. Trombosis crónica de las venas yugular interna y braquiocefálica izquierdas.